TC de tórax

Hallazgos:
Árbol traqueo-bronquial principal permeable. No se observa focos de condensación, derrame pleural ni neumotórax. Alteración de arquitectura pulmonar, caracterizada por extensas áreas de panalización, bronquiectasias, bronquiolectasias por tracción y retículo subpleural, periférico, bilateral y asimétrico, con predominio basal. Superficies pleurales y pericardio sin alteraciones. Corazón levemente aumentado de tamaño en forma difusa. Grandes vasos mediastínicos de trayecto conservado. Tronco de la arteria pulmonar mide 34 mm de diámetro. Aorta descendente mide 32 mm de diámetro. Ateromatosis calcificada aórtica. No se identifica linfonodos mediastínicos aumentados de tamaño. No se observan lesiones óseas infiltrativas ni destructivas. Vía biliar dilatada, presenta un cálculo calcificado en colédoco intrapancreático de aproximadamente 17 mm . Esófago torácico difusamente dilatado.

Impresión:
Enfermedad pulmonar difusa fibrosa, de patrón consistente con UIP. Dilatación del tronco de la arteria pulmonar. Ateromatosis calcificada aortica. Coledocolitiasis. Dilatación esofágica sugerente de un trastorno motor.